Tomografía computada de tórax

Hallazgos:
Árbol tráqueo-bronquial principal permeable. Grandes vasos mediastínicos de trayecto y calibre normal, con calcificaciones parietales del arco aórtico, aorta descendente y tronco arterial braquiocefálico derecho. Moderado a severo enfisema bilateral, mayor hacia ambos lóbulos superiores. Imágenes de aspecto cicatricial hacia ambos vértices pulmonares. Cuatro nódulos de hasta 6mm en el lóbulo superior derecho, uno de 3mm en el lóbulo medio y cinco nódulos de hasta 5mm el lóbulo superior izquierdo. Bandas atelectásicas en ambos lóbulos inferiores. Bronquiectasias hacia los segmentos basales posteriores de ambos lóbulos inferiores. No se observa derrame pleural. No se observa linfonodos mediastínicos aumentados de tamaño. Corazón de tamaño normal. En cortes abdominales se observan imágenes hipodensas de hasta 37mm en el lóbulo hepático izquierdo, colelitiasis, e imágenes hipodensas renales bilaterales probablemente quísticas.

Impresión:
Moderado a severo enfisema pulmonar. Imágenes de aspecto cicatricial hacia ambos vértices pulmonares. Nódulos pulmonares bilaterales de naturaleza indeterminada. Bronquiectasias basales posteriores en ambos lóbulos inferiores. Imágenes hipodensas en el lóbulo hepático izquierdo que se sugiere estudio dirigido. Colelitiasis Probables quistes renales.